Informe de TC de tórax

Hallazgos:
Aorta torácica de trayecto y calibre normal. No se observa placas de ateroma calcificadas. Tronco de arteria pulmonar y ramas principales de calibre normal, permeables. Tronco arterial braquiocefálico derecho, carótida común izquierda y subclavia izquierda de trayecto y calibre conservado. Se observan pequeñas calcificaciones a nivel de bifurcación del tronco arterial braquiocefálico derecho. Calcificaciones a nivel del tercio proximal de la arteria coronaria descendente anterior. Árbol traqueobronquial principal permeable. Bandas atelectásicas bilaterales. Pequeño nódulo de 4 mm en segmento basal posterior de lóbulo inferior izquierdo, de aspecto indeterminado. No se observan focos de condensación. No se observa derrame pleural ni neumotórax. No se observan adenopatías mediastínicas. Corazón de tamaño normal.

Impresión:
Examen negativo para síndrome aórtico agudo. Pequeño nódulo pulmonar izquierdo de aspecto indeterminado.